Informe de TC de tórax
Hallazgos: Traquea y bronquios permeables, de calibre normal. Parénquima pulmonar de estructura normal, sin focos de condensación ni nódulos sospechosos. Superficies pleurales normales, sin derrame. Aorta torácica y arteria pulmonar de calibre conservado. Corazón de tamaño normal. No se observan adenopatías hiliares o mediastínicas. No se observan masas mediastínicas. En particular la región subaórtica y paratraqueal derecha no se observan alteraciones. No se identifican lesiones óseas destructivas o infiltrativas
Impresión: Examen sin hallazgos significativos.